Hallazgos: Árbol traqueo bronquial principal permeable. No se observan focos de condensación ni nódulos pulmonares. Fina banda atelectásica subsegmentaria basal izquierda. Superficies pleurales sin alteraciones. Leve derrame pericárdico distribuido en la superficie diafragmática. Corazón de tamaño normal. Grandes vasos mediastínicos de trayecto y calibre normales. No se observan linfonodos mediastínicos aumentados de tamaño. Pequeño nódulo hipodenso de 12 mm en el lóbulo tiroideo derecho. Esqueleto torácico sin alteraciones.
Impresión: Leve derrame pericárdico. Fina banda atelectásica subsegmentaria basal izquierda. Nódulo tiroideo derecho.